Tomografía computada de tórax

Hallazgos:
Tráquea y bronquios principales permeables. No se observa imágenes de condensación. Signos de segmentectomía apical del lóbulo superior derecho. Opacidad nodular en vidrio esmerilado de 16 mm en segmento anterior del lóbulo superior izquierdo (imagen 74), de mayor tamaño que en estudio previo (antes 12 mm), cuyo componente quístico periférico ha aumentado de tamaño. La opacidad en vidrio esmerilado lingular paracisural mide 17 mm (imagen 150), previamente medía 16 mm. Otro nódulo en vidrio esmerilado de 8 mm en segmento superior del lóbulo inferior izquierdo (imagen 78), de mayor tamaño que estudio previo (antes 6 mm). Otros nódulos en vidrio esmerilado de 5 mm en segmento anterior (imagen 84) y de 4 en segmento apicoposterior de lóbulo superior izquierdo, sin cambios. Nódulos sólidos de 3 mm en segmento lateral del lóbulo medio (imagen 125) y en segmento basal lateral del lóbulo inferior derecho (imagen 181), sin cambios. No se observa derrame pleural. No se identifica adenopatías mediastínicas. Corazón de tamaño normal. Calcificaciones coronarias. Vasos mediastínicos de calibre y trayecto normal. Ateromatosis calcificada aórtica. Esqueleto torácico sin lesiones destructivas. Nódulo hipodenso tiroideo en el istmo de 18 mm. Quiste exofítico renal derecho de aspecto simple de 47 mm.

Impresión:
Nódulos pulmonares en vidrio esmerilado izquierdos, dos de ellos de mayor tamaño que en estudio previo, sospechosos de lesión neoplásica. Ateromatosis cálcica aortocoronaria.